INFORME DE TC DE TÓRAX

HALLAZGOS:
Árbol traqueo-bronquial principal permeable. Pulmones sin imágenes de condensación ni nódulos. Atelectasia subsegmentarias en lóbulo medio y língula. Superficies pleurales y pericárdica sin alteraciones. Corazón de tamaño normal. No hay representación de la vena yugular interna derecha. Restantes vasos mediastínicos de calibre y trayecto normales. Persiste la imagen quística de 18 mm el mediastino anterior y el tejido tímico con aspecto de hiperplasia, sin cambios. No han aparecido linfonodos mediastínicos aumentados de tamaño. Pequeño linfonodo hiliar derecho de 6 mm, sin cambios Esqueleto torácico sin lesiones traumáticas ni infiltrativas evidentes. Reservorio de quimioterapia pectoral derecho con catéter con extremo distal en vena cava superior. Pequeña hernia diafragmática posterior derecha con contenido adiposo, sin variaciones.

IMPRESIÓN DIAGNÓSTICA:
Examen sin evidencias de diseminación torácica. Signos de trombosis venosa crónica yugular interna derecha. Resto del examen sin cambios significativos.